TC de tórax

Hallazgos:
Tráquea y bronquios principales permeables. No se observan imágenes de condensación. Estabilidad en el tamaño de los nódulos del lóbulo medio y del segmento basal posterior izquierdo, de 4 mm (imágenes 146 y 287, respectivamente). No han aparecido nódulos de aspecto sospechoso. Banda atelectásica en la língula. Superficies pleurales y pericárdica sin alteraciones. Corazón de tamaño normal. Grandes vasos mediastínicos de trayecto y calibre conservados. Reservorio de quimioterapia en pared torácica superior izquierda con extremo distal del catéter en la vena cava superior. Esqueleto torácico sin lesiones de aspecto agresivo.

Impresión diagnóstica:
Estabilidad en el tamaño de los pequeños nódulos pulmonares.